HALLAZGOS:
Arbol traqueo-bronquial principal permeable. Con secreciones mucosas en su interior que se movilizan en el estudio post tos. En parénquima pulmonar se observa un patrón predominante de opacidades en vidrio esmerilado, asociado a opacidades reticulares interlobulillares e intralobulillares principalmente a nivel de lóbulos inferiores, con algunas bronquiectasias y bronquiolectasias por tracción. Sin un claro gradiente céfalo - caudal. Nódulo calcificado de 3 mm en el segmento superior del lóbulo inferior derecho, benigno. Superficies pleurales y pericardio sin alteraciones. Corazón de tamaño normal. Grandes vasos mediastínicos de calibre conservado. Origen común del tronco braquiocefálico y arteria carótida izquierda. Placas ateromatosas calcificadas marginales del arco aórtico, aorta descendente, vasos supraaórticos y arterias coronarias. Adenopatía paratraqueal inferior derecha de 10 mm con calcificaciones en su interior. Esqueleto torácico sin lesiones destructivas. Pequeña hernia hiatal.

IMPRESIÓN:
Enfermedad pulmonar difusa fibrosa, inconsistente para UIP. Adenopatías mediastínicas. Ateromatosis aorto-coronaria y vasos supraaórticos. Pequeña hernia hiatal.